HALLAZGOS:
Árbol tráqueo-bronquial principal permeable. Leve engrosamiento de las paredes bronquiales bilateral. No se observa imágenes de condensación. Bandas atelectásicas en lóbulos inferiores, de predominio a derecha. En el segmento basal posterior del lóbulo inferior derecho, se observa un nódulo sólido de 19 mm de diámetro, de contornos algo irregulares, que no realza tras la administración del medio de contraste. Pequeño nódulo de 3 mm en el segmento apicoposterior del lóbulo superior izquierdo. Leve derrame pleural bilateral mayor a izquierda. Grandes vasos mediastínicos de trayecto y calibre normales. Algunos linfonodos hasta 11 mm en relación a la cadena mamaria interna derecha. Linfonodos supraclaviculares izquierdos y paracardiacos derechos de hasta 13 mm, de mayor tamaño que en examen previo. Corazón de tamaño normal. Pericardio sin alteraciones. Pequeño nódulo subcutáneo en la región pectoral izquierda de 11 mm de diámetro, sin cambios. Esqueleto torácico sin lesiones.

IMPRESIÓN:
Nódulo pulmonar sólido en el lóbulo inferior derecho, sin variaciones respecto de TC de abdomen reciente, de etiología no precisada, pudiera ser de naturaleza infecciosa o una manifestación de patología linfoproliferativa. Adenopatías supraclaviculares izquierdas, mediastínicas y mamarias internas derechas. Leve derrame pleural bilateral. Nódulo subcutáneo izquierdo sin cambios. Pequeño nódulo pulmonar izquierdo de naturaleza indeterminada.